INFORME DE TC DE TÓRAX
HALLAZGOS: Árbol traqueobronquial principal permeable. Pulmones adecuadamente insuflados, sin imágenes de condensación ni nódulos sospechosos. Superficies pleurales y pericardio sin alteraciones. Pequeño defecto diafragmático posterior izquierdo, con herniación de contenido adiposo, sin signos de complicación. Corazón de tamaño normal. Grandes vasos mediastínicos de calibre normal y permeables. No se observan linfonodos mediastínicos aumentados de tamaño. Linfonodo epipericárdico derecho 4 mm, sin cambios. Esqueleto torácico sin lesiones agresivas. Cambios degenerativos de la columna dorsal.
IMPRESIÓN: Examen sin evidencias de diseminación torácica..